Informe de TC de tórax

Hallazgos:
Tubo traqueal con extremo distal a 4 cm de la carina. Tráquea y bronquios principales permeables. En el parénquima pulmonar se observan múltiples focos de relleno alveolar, que predominan en el lóbulo inferior izquierdo y lóbulo medio, sin bien también están presentes en lóbulo inferior derecho. Se asocia a focos de aumento de la densidad en “vidrio esmerilado” de distribución difusa en ambos campos con respeto relativo de los vértices pulmonares. Derrame pleural bilateral leve a moderado. Vía venosa yugular derecha con extremo distal en vena cava superior. Sonda enteral cursando por esófago torácico con extremo distal dirigido al abdomen. No se observa neumotórax. En esta adquisición sin contraste no observo alteraciones significativas en las estructuras vasculares mediastínicas.

Impresión:
Compromiso pulmonar descrito impresiona como primera posibilidad corresponder a neumonia multifocal.